Informe de TC de tórax
Hallazgos: Árbol tráqueo-bronquial principal permeable. Pulmones bien insuflados, sin imágenes de condensación. Se identifican pequeños nódulos de 2 mm, en segmento anterior del LSD y basal lateral del LII, sin cambios. Nódulo cisural de 6 mm y geométrico en relación a segmento basal anterior del LID, sin variaciones No se observa derrame pleural. No se observa linfonodos mediastínicos aumentados de tamaño. Grandes vasos mediastínicos de trayecto y calibre normal, permeables. El tronco de la arteria pulmonar mide 19 mm. Corazón de tamaño normal.
Impresión: Nódulos pulmonares bilaterales, de naturaleza indeterminada, sin cambios respecto a estudio anterior.